TC de tórax
Hallazgos: Árbol tráqueo-bronquial principal permeable. Grandes vasos mediastínicos de trayecto y calibre normal. Aorta con calcificaciones parietales. Pulmones bien insuflados, sin sombras de condensación. Nódulo de 3 mm de diámetro en el segmento anterior del lobulo superior derecho. No se observa derrame pleural. No se observa linfonodos mediastínicos aumentados de tamaño. Corazón de tamaño normal. Abundantes calcificaciones en arterias coronarias. Estructura ósea sin alteraciones
Impresión: Pequeño nodulo pulmonar de naturaleza indeterminada. Ateromatosis cálcica aórtica y coronaria. /addendum 11/15/2010 Addendum escrito por: Addendum: Donde dice: “nódulo de 3 mm de diametro en el segmento anterior del lóbulo superior derecho.” Debe decir: “nódulo de 3 mm de diametro en el segmento anterior del lóbulo superior izquierdo.”